TC de tórax

Hallazgos:
Vía aérea principal permeable. No se identifican focos de condensación ni nódulos sospechosos. Atelectasias subsegmentarias basales bilaterales. Algunas opacidades en vidrio esmerilado en los segmentos basales posterior y lateral del lóbulo inferior izquierdo. No se observa derrame pleural. Corazón aumentado de tamaño a expensas de ambas aurículas. Leve derrame pericárdico. Ateromatosis coronaria. Leve dilatación de la arteria pulmonar de hasta 32 mm. Resto de los grandes vasos mediastínicos de calibre normal. Ateromatosis aórtica y de vasos supraaórticos. No se observan linfonodos aumentados de tamaño. Fracturas antiguas clavicular izquierda y del aspecto posterolateral de los arcos costales superiores ipsilaterales. No se observan lesiones óseas destructivas. Ascenso de la unión esofagogástrica al tórax a través de una hernia hiatal de aproximadamente 38 mm. Hernias diafragmáticas posterolaterales bilaterales, con ascenso del tejido adiposo retroperitoneal. Sonda enteral.

Impresión:
Opacidades vidrio esmerilado izquierdas probabilidad intermedia de COVID 19 - Patrón inespecifico. Cardiomegalia. Leve derrame pericárdico. Ateromatosis aortocoronaria y de vasos supraaórticos. Leve dilatación de arteria pulmonar, inespecífico. Fracturas antiguas clavicular y costales superiores, todas a izquierda. Hernias hiatal y diafragmáticas posterolaterales bilaterales.